Descripción de hallazgos:
Árbol traqueobronquial principal permeable. Grandes vasos mediastínicos de calibre y trayecto normales. Pulmones levemente hipoinsuflados, con atelectasias subsegmentarias bi basales y en lóbulo medio. Adyacente a la cisura mayor derecha se observa un nódulo pulmonar de base pleural de 4 mm. Adyacente a la cisura izquierda se observa un nódulo de base pleural de 6 mm. Nódulo sólido de 2 mm en el segmento antero medial del lóbulo inferior izquierdo. Nódulo calcificado de 7 mm en el segmento posterior del lóbulo inferior derecho. No se observa derrame pleural. No se observan linfonodos mediastínicos aumentados de tamaño. Corazón de tamaño normal. No se observa derrame pericárdico. Esqueleto torácico sin lesiones evidentes.

Impresión:
Nódulo sólido en el segmento antero medial del lóbulo inferior derecho de características indeterminadas. Nódulos pulmonares de base pleural (linfonodos intrapulmonares) y nódulo calcificado de características benignas.